Hallazgos: Los nódulos pulmonares bilaterales y la condensación en el lóbulo superior no presenta cambios de tamaño ni morfología. No se han agregado focos de condensación. Superficies pleurales normales. Corazón y grandes vasos sin cambios. Leve aumento de tamaño de las adenopatías mediastínicas, las cuales se observan mejor definidas en este estudio. Por ejemplo, la adenopatía subcarinal que medía 1,2 cm de diámetro menor actualmente mide 1,5. Existen las adenopatías supraclaviculares y axilares bilaterales. Las del lado izquierdo han aumentado de tamaño. En particular, una que medía 2,9 cm actualmente mide 3,5.